TC de tórax

Antecedentes clínicos:
No se cuenta con antecedentes clínicos ni exámenes previos.

Descripción de hallazgos:
Vía aérea principal permeable, de paredes engrosadas en forma difusa. No se observa focos de condensación ni nódulos pulmonares de carácter sospechoso. Pequeños nódulos pulmonares bilaterales de 2 mm, impresionan corresponder a impactación mucosa. No se observa derrame pleural. Grandes vasos mediastínicos de calibre conservado. Extensas calcificaciones parietales aórticas. Corazón aumentado de tamaño. Calcificaciones coronarias y signos de revascularización miocárdica. No se observa adenopatías. Dispositivo marcapasos en hemitórax izquierdo, con extremos de electrodos en orejuela derecha y ventrículo derecho. No se observa lesiones óseas destructivas. Alambres de esternotomía continuos.

Impresión:
Ateromatosis aortocoronaria.